INFORME DE TC DE TÓRAX
DESCRIPCIÓN DE HALLAZGOS: Árbol traqueo-bronquial principal permeable. Bronquiectasias cilíndricas en lóbulos inferiores y, en menor medida, en lóbulo medio y língula. No se observa imágenes de condensación ni derrame pleural. Áreas de enfisema centrolobulillar y paraseptal y quistes pulmonares en bases pulmonares, predominantemente periféricos, los de mayor tamaño con calcificaciones irregulares. Vena subclavia izquierda permeable, de calibre conservado. Vena subclavia derecha, permeable, de calibre conservado hasta la confluencia con la vena yugular interna, donde se hace filiforme. Vena yugular interna izquierda permeable, pero con disminución de calibre hasta hacerse filimorme a nivel supraclavicular. Vena yugular interna derecha permeable con disminución difusa de su calibre. Vena braquiocefalica derecha filiforme y vena cava superior permeable pero marcadamente disminuida de calibre, hasta 4 mm , con escaso flujo. Vena braquiocefalica izquierda permeable, de calibre conservado. El medio contraste inyectado por vía venosa periférica izquierda tiene flujo preferencial a través del sistema hemiácigos - ácigos, para drenar a través de la vena cava inferior. El cayado de la vena ácigos está permeable, también recibe algo de flujo colateral de venas vertebrales y de la pared torácica. Corazón de tamaño normal. Pericardio sin alteraciones. Grandes vasos mediastínicos de calibre normal. El tronco de la arteria pulmonar mide 26 mm. Ateromatosis calcificada aortocoronaria. Linfonodos mediastínicos menores a 10 mm. Tiroides aumentada de tamaño. Destaca un nódulo ubicado bajo el lóbulo derecho sólido de 18 mm, que presenta la misma densidad que la glándula tiroides pero aparentemente está separado de ésta por un fino plano de clivaje adiposo. Catéter venoso central cursando por vena cava inferior con extremo distal en aurícula derecha, casi a nivel del plano de la válvula tricúspide. No se observa lesiones óseas infiltrativas ni destructivas. Alteración difusa de la densidad ósea, concordante con nefropatía crónica.
IMPRESIÓN: Trombosis de aspecto crónico de venas yugulares internas, vena braquiocefalica derecha y vena cava superior, según lo descrito. Bronquiectasias bilaterales. Enfermedad pulmonar quística con nódulos calcificados, dados los antecedentes, considerar amiloidosis. Si existe síndrome de Sjögren asociado, se puede agregar a los diagnósticos diferenciales neumonía intersticial linfoidea (LIP) y enfermedad por depósito de cadenas livianas. Ateromatosis calcificada aortocoronaria. Bocio. Nódulo infratiroideo derecho, que puede ser de origen tiroideo o paratiroideo.